Hallazgos: Tráquea y bronquios principales permeables. Opacidades reticulares y panalización subpleurales con gradiente ápico-basal asociado a bronquiectasias y bronquiolectasias por tracción. Presenta disminución de las áreas de vidrio esmerilado en relación al estudio previo. Similar extensión de la fibrosis y áreas de panalización. No se identifican focos de condensación, derrame pleural ni nódulos pulmonares sospechosos. El tronco de la arteria pulmonar se encuentra dilatado, mide 39 mm. Aorta torácica de calibre normal. Ateromatosis calcificada aórtica, de vasos supraaórticos y coronarios. Aumento de tamaño de cavidades cardíacas derechas. No se identifica derrame pericárdico. No se observa linfonodos mediastínicos mayores a 10 mm. Cambios degenerativos de columna dorsal. Resto del estudio sin cambios significativos.
Impresión: Enfermedad pulmonar difusa compatible con UIP con similar extensión de los elementos de fibrosis y disminución de las áreas de vidrio esmerilado respecto al estudio previo.